Descripción de hallazgos: Árbol traqueo-bronquial permeable. Leve engrosamiento de las paredes broquiales. Pulmones hipoinsuflados. Elevación del hemidiafragma derecho, con aparente disminución del volumen pulmonar. Leve disminución de las opacidades en vidrio esmerilado y áreas de engrosamiento septal en el campo pulmonar derecho. Han aparecido algunas opacidades en vidrio esmerilado y pequeños focos de condensación periféricos con leve dilatación bronquial en su espesor, en el lóbulo superior izquierdo. En algunos zonas se observa un patrón perineal lobulillar. Atelectasias parciales bibasales. Moderado derrame pleural izquierdo y leve a derecha. Mínimo enfisema centroacinar y paraseptal, sin cambios. Corazón de tamaño normal. Pericardio sin alteraciones. Grandes vasos mediastínicos de trayecto y calibre normales. Placas ateromatosas calcificadas aórticas y de vasos supraórticos. Han disminuido de tamaño las adenopatías prevasculares, paratraqueales e hilares derechas, miden hasta 9 mm de diámetro menor. Esqueleto torácico sin lesiones traumáticas ni infiltrativas evidentes. Se ha retirado el catéter venoso yugular derecho.
Impresión: La presencia de vidrio esmerilado, condensación periférica y patrón perilobulillar plantean la posibilidad de una neumonía organizada, posiblemente asociado a un compromiso infeccioso. Un compromiso neoplásico parece poco probable. Disminución significativa de tamaño de las adenopatías mediastínicas e hiliares a derecha. Derrame pleural bilateral leve. Resto del estudio sin cambios.